Descripción de hallazgos: Árbol traqueo bronquial principal permeable. Pulmones bien insuflados, con múltiples nódulos bilaterales distribuidos al azahar, de predominio en el pulmón derecho y de ubicación subpleural, el de mayor tamaño de 9 mm de diámetro máximo. No se observan focos de condensación. Leve derrame pleural derecho. No se observan linfonodos mediastínicos mayores de 10 mm. Grandes vasos mediastínicos de trayecto y calibre conservado. Corazón de tamaño normal, sin derrame pericárdico.
Impresión diagnóstica: Control Ca de colon, con numerosas imágenes nodulares, pulmonares bilaterales, sospechosa de implantación secundaria. Leve derrame pleural derecho.